TOMOGRAFÍA COMPUTADA DE TÓRAX

DESCRIPCIÓN DE HALLAZGOS:
Tráquea y bronquios permeables, de calibre conservado. Pequeños nodulos pulmonares bilaterales, sin cambios de tamaño incluido el nódulo en vidrio esmerilado del segmento basal posterior del lóbulo inferior izquierdo, todos menores de 5 mm de diámetro. No se observan focos de condensación. Superficies pleurales normales. Grandes vasos mediastínicos de trayecto y calibre normales. Corazón de tamaño normal. Pericardio sin alteraciones. Calcificaciones parietales aórticas. Linfonodos mediastínicos normales.

IMPRESIÓN:
Pequeños nódulos pulmonares de naturaleza indeterminada., estables en tamaño Ateroesclerosis cálcica aórtica.